TC de tórax

Antecedentes clínicos:
Nódulo pulmonar solitario. Disfagia. Alteración de la marcha.

Descripción de hallazgos:
Vía aérea central principal permeable. Leve engrosamiento bronquial bilateral. No se identifican focos de condensación ni nódulos pulmonares sospechosos. Nódulo de 7 mm con patrón de calcificación benigna en el lóbulo superior derecho (imagen 136). También se identifican otros pequeños nódulos calcificados menores de 2 mm en pulmón derecho (imágenes 115, 189, 199), benignos. Corazón de tamaño normal. Calcificaciones coronarias y en el plano valvular aórtico Leve dilatación de la aorta torácica ascendente que alcanza los 41 mm. El arco mide 27 mm y la aorta descendente 24 mm. Placas parietales calcificadas en arco aórtico, aorta descendente y en troncos supraaórticos. Tronco de la arteria pulmonar de 18 mm. Superficies pleurales y pericardio sin alteraciones. No se observan linfonodos mediastínicos aumentado de tamaño. Algunas calcificaciones en linfonodos paratraqueales, subcarinales e hiliares derechos. Esqueleto torácico sin lesiones agresivas evidentes. Cambios degenerativos en columna y en articulaciones glenohumerales, estas últimas con algunas calcificaciones peri articulares. Esófago torácico de aspecto habitual en este estudio.

Impresión:
Nódulo pulmonar derecho calcificado, benigno. Leve dilatación de la aorta ascendente. Ateromatosis cálcica aórtica, coronaria y de troncos supraaórticos. Calcificaciones valvulares aórticas.